Informe de TC de tórax
Hallazgos: Árbol traqueo bronquial principal permeable. Pulmones regularmente insuflados, sin focos de condensación ni nódulos mayores a 5 mm. Tenues opacidades reticulares en el aspecto declive de ambos lóbulos inferiores, probablemente por hipoventilación. Banda atelectásica subsegmentaria en el segmento medial del lóbulo medio. Superficies pleurales sin alteraciones. Corazón de tamaño normal. Pericardio sin alteraciones. Grandes vasos mediastinicos de trayecto y calibre conservados. No se identifican linfonodos mediastínicos aumentados de tamaño. Esqueleto torácico sin alteraciones. Hígado de forma y tamaño conservados, con disminución difusa de su densidad. Vesícula moderadamente distendida, con cálculos en su interior.
Impresión diagnóstica: Tomografía computada de tórax, sin hallazgos de significado patológico. Esteatosis hepática difusa y colelitiasis como hallazgo incidental.